Informe de TC de tórax
Hallazgos: Árbol tráqueo-bronquial principal de calibre normal y permeable. Pulmones con algunas bandas atelectásicas en ambos lóbulos inferiores, sin condensación ni nódulos. No hay derrame pleural ni neumotórax. Aorta torácica, troncos arteriales supra aórticos y arteria pulmonar de calibre normales. Corazón de tamaño normal, sin derrame pericardico. No se observa linfonodos mediastínicos mayores a 10 mm. Fractura del tercio lateral de la clavícula izquierda, desplazada, con disyunción entre los fragmentos de aproximadamente 8 mm, angulada hacia anterior, asociada a aumento de la atenuación del tejido adiposo adyacente. Articulaciones acromio-claviculares y esterno-clavicualres congruentes. Fractura de la apófisis transversa izquierda de T11, no desplazada, de T12 y L1, levemente desplazada hacia lateral 5 y 7 mm respectivamente. En relación al esternón izquierdo se identifican dos rasgos de fractura oblicuos, uno a nivel del cuello no desplazada y otro a nivel del cuerpo escapular, no desplazada, que se extiende a la espina. Se visualiza pequeña imagen redondeada con densidad de aire, en relación a la articulación del manubrio con el cuerpo esternal, no evidenciándose fracturas a este nivel. Disminución difusa de la densidad hepática.
Impresión diagnóstica: Fractura clavícula izquierda, desplazada. Fracturas apófisis transversa de T11, no desplazada, y de T12 y L1 levemente desplazadas. Fractura conminuta escapular, sin desplazamiento. Bandas atelectásicas en ambos lóbulos inferiores.